Informe de TC de tórax
Hallazgos: Arbol traqueobronquial principal permeable. Pulmones adecuadamente insuflados. Persiste una opacidad nodular de 5 mm en vidrio esmerilado en el segmento ápico-posterior del lóbulo superior izquierdo, sin cambios significativos respecto al estudio previo. Ha aparecido un foco mal delimitado en vidrio esmerilado subpleural en el segmento lateral del lóbulo medio, probablemente de naturaleza inflamatoria-infecciosa. Superficies pleurales sin alteraciones. Corazón de tamaño normal. Pericardio sin alteraciones. Grandes vasos mediastínicos de trayecto y calibre conservado. Placas de ateroma calcificadas en el arco aórtico y en el origen de la arteria descendente anterior. No se identifican linfonodos mediastínicos aumentados de tamaño. Espondilosis dorsal. Resto sin cambios significativos respecto a estudio previo.
Impresión diagnóstica: Control de nódulo en vidrio esmerilado de 5 mm en LSI, estable. Foco de aspecto inflamatorio en el LM, previamente no visible. Ateromatosis cálcica aórtica y coronaria.